Tomografía computada de tórax
Hallazgos: Tubo endotraqueal en posición baja, al menos 2 cm la carina. Árbol traqueo-bronquial principal permeable. Condensación y atelectasia en las regiones posteriores y mediales bibasales de los lóbulos inferiores. No se observan nódulos mayores a 4 mm. Corazón levemente aumentado de tamaño. Pericardio fino. Grandes vasos mediastínicos de trayecto normales. Aorta ascendente mide hasta 38 mm en el eje axial. Tronco arterial pulmonar mide 29 mm en el mismo eje. No se observan linfonodos mediastínicos aumentados de tamaño. Vía venosa subclavia derecha con extremo distal en vena cava superior. Burbuja aérea adyacente al extremo distal. Sonda enteral avanzada hacia abdomen No se observan lesiones traumáticas ni infiltrativas en el esqueleto torácico
Impresión diagnóstica: Condensación y atelectasia en los lóbulos inferiores. Con este examen no es posible determinar si corresponde sólo atelectasia o un compromiso infeccioso concomitante.